Tomografía computada de tórax
Descripción de hallazgos: Tráquea y bronquios principales permeables y de calibre conservado. No se observan focos de condensación ni nódulos sospechosos. Pequeñas opacidades nodulares no mayores de 3 mm. Superficies pleurales normales, sin derrame. Grandes vasos mediastínicos de trayecto y calibre normal. Corazón de tamaño normal. No se observan linfonodos hiliares o mediastínicos aumentados de tamaño. No se identifican lesiones óseas. Pequeño nódulo tiroideo izquierdo de 6 mm.
Impresión: Examen sin hallazgos sugerentes diseminación de su enfermedad en el tórax.